Informe de TC de tórax

Descripción de hallazgos:
Vía aérea principal permeable. No se observan focos de condensación ni nódulos pulmonares mayores de 4 mm. No se observa derrame pleural. Grandes vasos mediastínicos permeables. Corazón de tamaño normal. Prótesis valvular aórtica. Catéter reservorio, con extremo distal en vena cava superior. Linfonodos mediastínicos de tamaño normal. Alambres de esternotomía continuos. Esqueleto torácico sin lesiones destructivas.

Impresión diagnóstica:
Examen sin evidencias de diseminación de enfermedad de base.